TC DE TÓRAX

DESCRIPCIÓN DE HALLAZGOS:
Artefacto por movimiento respiratorio y adquisición en espiración. Tráquea y bronquios principales permeables, con algunas secreciones en bronquio fuente derecho. Aumento de densidad de las partes blandas cervicales anteriores, describiendo un trayecto hasta la tráquea, la que presenta leve engrosamiento parietal anterior, posiblemente secuelar de traqueostomía. Algunas bronquiolectasias bronquiectasias quísticas con impactaciones mucosas en el lóbulo superior derecho, sin cambios. Engrosamientos pleuropulmonares retráctiles apicales derechos, de aspecto residual, Se han resuelto las atelectasias bibasales, actualmente sólo algunas subsegmentarias. No se observa condensaciones. Ha aparecido una opacidad nodular focal en el segmento posterior del lóbulo superior derecho, de 11 mm. Pequeños nódulos calcificados del LID, benignos. No se observa derrame pleural. Grandes vasos mediastínicos permeables y de calibre normal. Corazón de tamaño normal, no se observa derrame pericárdico. No se identifica adenopatías. Hernia hiatal con ascenso del fondo gástrico y dilatación esofágica asociada. Tiroides levemente aumentada de tamaño, con pequeños nódulos hipodensos bilaterales. No se observa lesiones óseas destructivas. Hemangioma del cuerpo vertebral L1.

IMPRESIÓN DIAGNÓSTICA:
Bronquiectasias del lóbulo superior derecho. Aparición de una opacidad nodular focal en el lóbulo superior derecho, de naturaleza indeterminada. Se sugiere controlar. Hernia hiatal. Bocio y nódulos tiroideos.